HALLAZGOS:
Árbol traqueo-bronquial principal permeable. No se observa focos de condensación ni nódulos de carácter sospechoso. Opacidades reticulares periféricas de predominio basal, asociadas engrosamiento septal, bronquiectasias y bronquiolectasias por tracción y opacidades en vidrio esmerilado, similares al estudio previo. No se observa panalizaciòn. Superficies pleurales y pericardio sin alteraciones. Corazón de tamaño normal. Grandes vasos mediastínicos de calibre y trayecto normales. Linfonodos mediastínicos bilaterales e hiliares a derecha levemente aumentados de tamaño, sin variaciones. Esqueleto torácico sin lesiones traumáticas ni infiltrativas evidentes.

IMPRESIÓN:
Enfermedad pulmonar intersticial fibrótica, consistente con UIP, sin variaciones significativas. Adenopatías mediastínicas e hiliares sin cambios.